TC de tórax

Hallazgos:
Arbol traqueo bronquial principal permeable. No se observa focos de condensación. Nódulo paracisural derecho de 3 mm. Superficies pleurales y pericárdicas sin alteraciones. No hay derrame pleural. Corazón de tamaño normal. Grandes vasos mediastínicos de trayecto y calibre conservado. Aorta ascendente. Mide 31 mm. La aorta descendente mide 22 mm y el tronco de la arteria pulmonar 24 mm. Linfonodos mediastínicos no aumentados de tamaño, esqueleto óseo sin lesiones destructivas . Riñón izquierdo de forma y tamaño conservado, presenta una litiasis de 2.7 mm, con 108 UH no obstructiva. Timo remanente.

Impresión diagnóstica:
Nódulo pulmonar sugerente de linfonodo. Nefrolitiasis izquierda no obstructiva.